TC de tórax
Hallazgos: Árbol tráqueo bronquial principal permeable. Nódulos pulmonares bilaterales de aspecto sólido, el de mayor tamaño mide 13 mm. (imagen 221) en el segmento basal posterior del lóbulo inferior derecho, que no ha variado significativamente de tamaño respecto a estudio previo. El resto de los nódulos se mantiene de similares tamaño y número. No se observan focos de condensación. Bandas atelectásicas subsegmentarias bibasales. Superficies pleurales y pericardio sin alteracione. Corazón de tamaño normal. Grandes vasos mediastínicos de calibre y trayecto habitual. Ateromatosis cálcica en el arco aórtico, aorta descendente y en la arteria carótida común izquierda. No se observa linfonodos mediastínicos e hiliares mayores de 10 mm. Esófago dilatado asociado a hernia hiatal por deslizamiento. Hernia diafragmática posterior derecha con contenido adiposo, sin cambios respecto a estudio previo. Esqueleto torácico sin lesiones destructivas. Catéter de reservorio en región pectoral derecha, con extremo distal en aurícula derecha.
Impresión: Nódulos pulmonares bilaterales sin cambios respecto a estudio previo. Ateromatosis aórtica y de vasos supraaórticos.